TC de tórax
Hallazgos: Examen limitado por importante artefacto de movimiento e hipoinsuflación pulmonar. Árbol traqueo-bronquial principal permeable. Condensaciones - atelectasias en los segmentos basales posteriores y laterales de ambos lóbulos inferiores, asociados a tenues opacidades en vidrio esmerilado peribroncovasculares. Atelectasias subsegmentarias bibasales. Nódulo redondeado de 7 mm adyacente a la cisura mayor en el lóbulo medio (imagen 100). Otro nódulo de 5 mm en el segmento lateral del mismo lóbulo (imagen 124). Derrame pleural derecho de leve cuantía. Pericardio sin derrame. Corazón de tamaño normal. Grandes vasos mediastínicos de trayecto y calibre normales. No se observa linfonodos mediastínicos aumentados de tamaño. Esqueleto torácico sin lesiones destructivas ni infiltrativas evidentes. Nódulos tiroideos derechos, con algunas calcificaciones.
Impresión: Condensaciones - atelectasias en ambos lóbulos inferiores, asociados opacidad en vidrio esmerilado, que puede estar en contexto de cuadro inflamatorio-infeccioso. se sugiere controlar. Nódulos pulmonares derechos, indeterminados. Derrame pleural derecho. Nódulos tiroideos de naturaleza indeterminada, se sugiere estudio ecográfico.